Informe de TC de tórax

Hallazgos:
Grandes vasos mediastínicos permeables, de trayecto y calibre normal. Leve ateromatosis calcica aortica. Corazón de tamaño normal. Se observan algunos linfonodos mediastínicos aumentados de tamaño. Árbol tráqueo-bronquial principal permeable. Pulmones regularmente insuflados, pequeñas bandas atelectásicas subsegmentarias bibasales. No se observan focos de condensación ni masas pulmonares. No se observa derrame pleural.

Impresión diagnóstica:
Bandas atelectásicas subsegmentarias bibasales